Informe de TC de tórax

Hallazgos:
Árbol traqueo-bronquial principal permeable. Pulmones adecuadamente insuflados, sin imágenes de condensación ni nódulos sospechosos. Alteración pulmonar intersticial de limitada extensión caracterizada por retículo fino, con tenues focos de atenuación en vidrio esmerilado, de distribución subpleural y predominio basal, asociado a opacidad hipo ventilatoria. Broncolectasias por tracción aisladas. No se observa panalización. Superficies pleurales y pericardio sin alteraciones. Corazón de tamaño normal. Grandes vasos mediastínicos de trayecto y calibre normales. Placas ateromatosas calcificadas marginales en aorta y coronarias. No se observan linfonodos mediastínicos aumentados de tamaño. Esqueleto torácico sin lesiones traumáticas ni destructivas, con algunos cambios degenerativos multisegmentarios.

Impresión:
Enfermedad pulmonar intersticial de limitada extensión, sin elementos de especificidad. Discreta ateromatosis aortocoronaria.